Informe de TC de tórax

Descripción de hallazgos:
Árbol traqueo-bronquial principal permeable. No se observan imágenes de condensación. Nódulo en vidrio esmerilado de 7mm en segmento posterior del lóbulo superior izquierdo, sin cambios. Superficies pleurales y pericardio sin alteraciones. Corazón de tamaño normal. Grandes vasos mediastínicos de trayecto y calibre normales. No se observan linfonodos mediastínicos aumentados de tamaño. Esqueleto torácico sin lesiones traumáticas ni infiltrativas evidentes. Neumoperitoneo laminar.

Impresión diagnóstica:
Nódulo pulmonar subsólido del LSI, sin cambios respecto a estudio previo. Neumoperitoneo